TC de tórax

Descripción de hallazgos:
Vía aérea central permeable. No se observan focos condensación. Pequeños nódulos sólidos de 4 mm en el segmento lateral del lóbulo medio (imagen 162), de 3 mm en el segmento apicoposterior de lóbulo superior izquierdo (imagen 58) y un tercer nódulo de 3 mm en la língula (179), inespecíficos. No se observa nódulos de morfología sospechosa. No se observa derrame pleural ni pericárdico. Corazón de tamaño normal. Grandes vasos mediastínicos de trayecto calibre normal. No se observa adenopatías mediastínicas, hiliares ni axilares. Tampoco hay evidencia de lesiones óseas traumáticas ni infiltrativas.

Impresión diagnóstica:
Sin hallazgos de significado patológico específico.